Informe de TC de tórax

Hallazgos:
Árbol tráqueo-bronquial principal permeable. Pulmones bien insuflados, sin sombras de condensación. El nódulo del lobulo inferior izquierdo descrito en examen previo ya no es visible. No se observa derrame pleural. No se observa linfonodos mediastínicos aumentados de tamaño. Corazón de tamaño normal. Grandes vasos mediastínicos de trayecto y calibre normal. No se observan lesiones óseas destructivas en el segmento evaluado.

Impresión:
Control de melanoma operado, sin evidencias de diseminación intratoracica..